TC de tórax

Hallazgos:
Vía aérea principal permeable. No se observa imágenes de condensación ni nódulos pulmonares mayores de 4 mm. Superficies pleurales sin alteraciones. Corazón de tamaño normal. Pericardio sin alteraciones. Grandes vasos mediastínicos de trayecto y calibre conservados. No se observan linfonodos hiliares ni mediastínicos aumentados de tamaño. Esqueleto torácico sin evidencias de lesiones traumáticas ni infiltrativas evidentes. Engrosamiento parietal difuso de los segmentos visibles del colon de aspecto inflamatorio. Riñones disminuido de tamaño, de parénquima adelgazado, con algunos quistes de aspecto simple bilaterales, sin hidronefrosis.

Impresión diagnóstica:
Tomografía computada de tórax sin hallazgos significativos. Colitis. Signos de nefropatía crónica bilateral.